TC de tórax

Hallazgos:
Árbol tráqueo-bronquial principal permeable. Grandes vasos mediastínicos de trayecto y calibre normal. Pulmones bien insuflados. Múltiples nódulos en ambos pulmones de distintos tamaños y formas, el mayor de ellos se ubica en el lóbulo medio, mide 28 mm. Signos de fibrosis caracterizada por áreas reticulares de distribución basal y periférica, con algunas pequeñas áreas de panalización de predominio en base derecha y bronquiolectasias por tracción. No se observa derrame pleural. Masa axilar derecha, con centro necrótico, que mide 89 x 67 mm, que impresiona originarse del músculo serrato mayor. No se observa invasión de parrilla costal. Linfonodos mediastínicos aumentados de tamaño, principalmente en ventana aorto-pulmonar y pretraqueales. Corazón de tamaño normal. Calcificaciones coronarias. Incidentalmente se observa aumento de densidad de 5 mm en arco costal anterior derecho, sin reacción periostica ni extensión local.

Impresión diagnóstica:
Masa axilar derecha, con centro necrótico que impresiona originarse del músculo serrato mayor. Múltiples nódulos pulmonares que sugieren implantes secundarios asociados a linfonodos mediastínicos aumentados de tamaño. Enfermedad pulmonar difusa con elementos de fibrosis, sin características típicas de UIP. Calcificaciones coronarias.